TOMOGRAFÍA COMPUTADA DE TÓRAX
DESCRIPCIÓN DE HALLAZGOS: Tráquea y bronquios permeables, de calibre normal. Parénquima pulmonar de estructura conservada, sin focos de condensación ni nódulos. No se observa derrame pleural. Grandes vasos de trayecto y calibre conservado. Corazón de tamaño normal. Linfonodos hiliares y mediastínicos normales.
IMPRESIÓN: Examen sin hallazgos sugerentes de diseminación secundaria en el tórax.